TC de tórax

Hallazgos:
Examen técnicamente adecuado, con buena opacificación de la arteria pulmonar y sus ramas. Defectos de llene centrales en ramas pulmonares principales derecha e izquierda, que se extiende forma parcial a todas las ramas lobares y algunas subsegmentarias. Tronco de la arteria pulmonar de 26 mm de diámetro. Aumento de tamaño de ventrículo derecho con rectificación del septo interventricular, con relación VD/VI mayor a 1. Grandes vasos mediastínicos sin alteraciones. No se observan linfonodos mediastínicos aumentados de tamaño. Superficies pleurales y pericardio sin alteraciones. Árbol traqueo-bronquial principal permeable. Atelectasias subsegmentarias bibasales. Foco de condensación en cuña en de base pleural en el segmento basal anteromedial del lóbulo inferior izquierdo, que pudiera estar en contexto de infarto pulmonar. Esqueleto torácico sin lesiones traumáticas ni infiltrativas evidentes.

Impresión:
Tromboembolismo pulmonar bilateral con signos de sobrecarga ventricular derecha. Atelectasias subsegmentarias bibasales con un foco de condensación en cuña en el lóbulo inferior izquierdo que pudiera estar en contexto de un infarto pulmonar.